Tomografía computada de tórax
Descripción de hallazgos: Vía aérea central permeable. Moderado enfisema pulmonar bilateral de predominio paraseptal y en lóbulos superiores. No observo nódulos pulmonares sospechosos ni masas. Nódulo alargado, de 3 mm en el segmento anterior del lóbulo superior izquierdo. No hay adenopatías mediastínicas, hiliares ni supra claviculares. Corazón de tamaño normal, no hay alteraciones peri cárdicas. Calcificaciones del arco aórtico. El arco aórtico muestra moderada cantidad de placas ateromatosas, el tronco arterial derecho y carótida común se ven permeable, la arteria subclavia izquierda se ve ocluida por material hipodenso en un corto trayecto, cercano a su origen, posterior a lo cual recibe flujo desde la vertebral ipsi lateral , el contraste en el trayecto distal es normal.
Impresión diagnóstica: Se confirma oclusión de arteria subclavia izquierda por material hipodenso que como primera posibilidad corresponde a placa blanda. Nódulo pulmonar indeterminado.